Descripción de hallazgos: Se logra adecuado contraste a nivel de arteria pulmonar y de ramas segmentarias. No se observan defectos de llene sugerentes de trombos. Arteria pulmonar a nivel de la bifurcación de calibre normal. Cámaras cardiacas de tamaño normal, no se observa desviación del septum. Relación VD/VI menor a 1. Árbol tráqueo-bronquial principal permeable. Grandes vasos mediastínicos de trayecto y calibre normal. Pulmones bien insuflados, sin imágenes de condensación ni nódulos. No se observa derrame pleural ni neumotórax. Linfonodos mediastínicos de tamaño normal.
Impresión diagnóstica: Examen sin signos actuales de tromboembolismo pulmonar.